TC de tórax
Hallazgos: Tráquea y bronquios principales permeables. Derrame pleural bilateral asociado a condensación y disminución de volumen pulmonar que compromete las regiones posteriores. Las regiones anteriores no se observan focos de condensación. Grandes vasos de configuración y calibre normal. Corazón de tamaño conservado. Vía venosa central insinuada en aurícula. Tubo traqueal bien situado. Fracturas costales múltiples.
Impresión: Derrame pleural bilateral asociado a condensación posterior que puede ser de origen atelectásico.